Descripción de hallazgos:
Tubo endotraqueal insinuado en bronquio derecho. Catéter venoso central con extremo distal en aurícula derecha. Sonda enteral avanzada hasta antro gástrico. Árbol tráqueo-bronquial principal permeable. Grandes vasos mediastínicos de trayecto y calibre normal. Pulmones hipo insuflados, con focos de condensación en lóbulos inferiores, de leve menor tamaño respecto a examen previo. Ha aparecido un tenue foco de condensación en el segmento posterior del LSI. Ha desparecido el foco de condensación del lóbulo medio. No se observan signos sugerentes de edema pulmonar. Minimo derrame pleural bilateral. No se observa linfonodos mediastínicos aumentados de tamaño. Corazón de tamaño normal. No se identifica derrame pericárdico.

Impresión:
Focos de condensación y atelectasia en lóbulos inferiores, de leve menor tamaño respecto a examen previo. Pequeño foco de condensación de reciente aparición en el segmento posterior del LSI.